Hallazgos: Examen técnicamente adecuado, con buena opacificación de la arteria pulmonar y sus ramas. Defecto de llene en el origen de las arterias para los segmentos superior y basales del lóbulo inferior derecho, compatibles con trombo agudo. También se observan pequeños defectos en arteria para el segmento anterior del lóbulo superior y medial del lóbulo medio. Tronco de la arteria pulmonar de 25 mm de diámetro. Cámaras cardiacas de tamaño conservado, con relación VD/VI es mayor a 1. No se observan trombos intracavitarios. Grandes vasos mediastínicos sin alteraciones. No se observan linfonodos mediastínicos aumentados de tamaño. Superficies pleurales y pericardio sin alteraciones. Árbol traqueo-bronquial principal permeable. Finas bandas atelectásicas subsegmentarias en ambos lóbulos inferiores. No se identifican imágenes de condensación ni nódulos. Esqueleto torácico sin lesiones infiltrativas.
Impresión diagnóstica: Tromboembolismo pulmonar agudo segmentario con signos de sobrecarga del VD. No se observan signos de enfermedad neoplásica del tórax.